Informe de TC de tórax

Hallazgos:
Árbol tráqueo-bronquial principal permeable, con contenido mucoso en bronquio fuente derecho y bronquio intermedio. Significativa disminución de volumen del pulmón derecho, asociado a persistencia de las opacidades pulmonares compatibles con atelectasias redondas ubicadas en el lóbulo medio e inferior derecho, sin cambios respecto a examen previo. El pulmón izquierdo se aprecia hiperinsuflado, sin imágenes patológicas. Persiste discreto enfisema centrolobulillar en lóbulos superiores. Pequeños nódulos de 3 mm en LSI (imágenes 32 y 52), sin cambios. Leve derrame pleural a derecha, de similar cuantía a examen previo, con engrosamiento y realce de la pleura adyacente. En relación al segmento basal posterior del lóbulo inferior se aprecia área nodular mal definida, que no presenta cambios respecto a examen previo. El corazón es de tamaño normal, sin derrame pericárdico. Fina calcificación pericárdica apical izquierda. Grandes vasos mediastínicos de calibre normal. Pequeñas placas ateromatosas calcificadas aórticas y en el origen de los vasos supraaórticos. Leve calcificación de la válvula aórtica. No se observa linfonodos mediastínicos aumentados de tamaño. Esqueleto torácico sin lesiones destructivas. Secuelas de fracturas costales a derecha. Signos de daño hepático crónico. En el segmento IV A y II, se aprecian al menos dos lesiones focales hipervaculares que miden 38 y 15 mm, respectivamente. Quistes hepáticos de aspecto simple, de hasta 8 mm. Leve a moderada ascitis.

Impresión:
Atelectasias redondas en lóbulo medio e inferior derecho, sin cambios significativos respecto al estudio previo. Leve derrame pleural derecho de aspecto crónico, con pequeño engrosamiento nodular basal, de similar cuantía a examen previo. Daño hepático crónico, con signos de hipertensión portal y lesiones focales hepáticas hipervasculares sugerentes de HCC. Se sugiere complementar con TC de abdomen y pelvis trifásico o RM de hígado. Mínimo enfisema pulmonar y pequeños nódulos pulmonares izquierdos de naturaleza indeterminada. Ateromatosis aórtica y de troncos supraaórticos.